Tomografía computada de tórax
Hallazgos: Adecuado contraste de arteria pulmonar y ramas segmentarias. No se observan defectos de llene sugerentes de trombos. Arteria pulmonar de calibre normal, mide 22 mm en el tronco. Cámaras cardiacas de tamaño normal, sin desviación de septo y con relación VD/VI menor a 1. Árbol tráqueo-bronquial principal permeable. Grandes vasos mediastínicos de trayecto y calibre normales. Pulmones bien insuflados, sin imágenes de condensación. No se observa derrame pleural ni neumotórax. No se observa linfonodos mediastínicos aumentados de tamaño. Disminución difusa de densidad hepática. Imágenes densas en el seno renal izquierdo compatibles con cálculos.
Impresión: Examen negativo para tromboembolismo pulmonar. Esteatosis hepática. Nefrolitiasis izquierda.